TOMOGRAFÍA COMPUTADA DE TÓRAX
HALLAZGOS: Tubo endotraqueal a 62 mm. de la carina. Vía venosa central con su extremo distal en vena cava superior. Sonda enteral con extremo distal en cuerpo gástrico. Edema y aumento de la atenuación del tejido celular subcutánea en mediastino anterior, a nivel del manubrio esternal. Grandes vasos mediastínicos de trayecto y calibre normal, con calcificaciones parietales en arco aórtico. Árbol tráqueo-bronquial principal permeable. Leve enfisema para septal bi apical. En parénquima pulmonar se identifican múltiples focos parcheados de relleno alveolar y focos con densidad en vidrio esmerilado, de distribución predominantemente peri broncovascular. En ambas bases pulmonares se observan también múltiples opacidades nodulares centro lobulillares. Leve derrame pleural bilateral, mayor a derecha. No se observa linfonodos mediastínicos aumentados de tamaño. Corazón de tamaño normal.
IMPRESIÓN: Enfermedad pulmonar multifocal, por etiología infecciosa o distress respiratorio. Leve derrame pleural bilateral, mayor a derecha. Enfisema paraseptal